Hallazgos:
Tubo valvulado aórtico con anillo metálico y cambios post quirúrgicos periaórticos, en mediastino y en vasos supraaórticos. Aumento densidad del tejido adiposo retroesternal, con pequeñas burbujas de gas de discreto mayor cantidad respecto a estudio previo. Con el uso de contraste ya no se define la colección retroesternal que se controla. Pequeño trayecto retroesternal, posiblemente post retiro de drenaje. Similar leve engrosamiento pericárdico y del tejidos adiposo adyacente. Tráquea y bronquios principales permeables. No se observan imágenes de condensación. Atelectasias bibasales. Leve derrame pleural bilateral, aumentando levemente a derecha. Resto de los grandes vasos mediastínicos de calibre y trayecto conservados.. Corazón aumentado de tamaño. No se identifican adenopatías mediastínicas. Resto sin cambios.

Impresión diagnóstica:
Cambios de aspecto inflamatorio infeccioso mediastínicos, con resolución significativa de la colección que se controla. Leve derrame pleural bilateral, con atelectasia bibasales. Resto del estudio no muestra cambios significativos.